TC DE TÓRAX

HALLAZGOS:
Tráquea y bronquios permeables. Atelectasias subsegmentaria en la língula. Nódulos pulmonares en seguimiento de similar tamaño; de 6 mm en el segmento basal lateral del LII (imagen 206), de 3 mm en LSI (imagen 138) y de tres milímetros en el segmento lateral del LM (imagen 170). Han aparecido algunas opacidades en vidrio esmerilado parcheadas bilaterales. Banda atelectásica en el lóbulo superior izquierdo. No se observan focos de condensación. Corazón de tamaño normal. Calcificaciones en la válvula aórtica. Grandes vasos mediastínicos de trayecto y calibre conservado. Escasas placas calcificadas en el arco aórtico y arterias coronarias. No se observan adenopatías hiliares o mediastínicas según criterio de tamaño. Estructura ósea sin lesiones traumáticas ni destructivas. Leves cambios degenerativos de la columna vertebral.

IMPRESIÓN DIAGNÓSTICA:
Nódulos pulmonares estables. Aparición de opacidades en vidrio esmerilado bilaterales inespecíficas, posiblemente inflamatorias. Ateromatosis aortocoronaria.